Tomografía computada de tórax
Hallazgos: Tráquea y vía aérea principal permeable. Pulmones adecuadamente insuflados, sin evidenciarse focos de condensación evidentes. Opacidades lineales basales bilaterales, de aspecto atelectásico secuelar. En el pulmón derecho se identifica los siguientes nódulos: - Segmento lateral del lóbulo medio de 3 mm. - Segmento basal anterior del lóbulo inferior, de 3 mm. - Segmento lingular inferior, de 3 mm. Se visualizan otros nódulos no mayores de 2 mm que estaban presentes también en estudio previo. Grandes vasos de configuración y calibre normal, con tronco de la arteria pulmonar que mide 2,5 cm. Aorta con calcificaciones parietales. No se identifican linfonodos mediastínicos aumentados de tamaño. Corazón de tamaño normal, sin signos de derrame pericárdico. No se identifica derrame pleural ni signos de neumotórax. Ascenso esofágico a través del hiato compatible con hernia hiatal. Catéter de quimioterapia cuyo ingreso es a través de vena subclavia izquierda y cuyo extremo distal impresiona estar en vena cava superior.
Impresión: Pequeños nódulos pulmonares sin cambios con respecto a examen previo.